INFORME DE TC DE TÓRAX

HALLAZGOS:
Árbol tráqueo-bronquial principal permeable. Bronquiectasias cilíndricas bilaterales, de predominio en el lóbulo inferior izquierdo y lóbulo medio. Persiste lesión nodular periférica de baja densidad en el segmento medial del LM, la que ha disminuido significativamente de tamaño al comparar con tomografías previas, actualmente mide 25 x 23 mm en sus ejes mayores (previo 29 x 30 mm), homogénea, mantiene contacto con la pared torácica anterior e impresiona en relación con la vía aérea distal. El retículo intralobulillar de lóbulos inferiores de predominio izquierdo, no presenta cambios significativos. No se observa condensaciones. Pleura sin alteraciones. Corazón de tamaño normal. Leve derrame pericárdico. Grandes vasos mediastínicos de trayecto y calibre normales, sin embargo, la relación arteria pulmonar/aorta ascendente es mayor de 1. Prominencia de arterias bronquiales. No se observa linfonodos mediastínicos aumentados de tamaño. Esqueleto torácico sin lesiones infiltrativas, leve disminución de altura cuerpos vertebrales dorsales medios e inferiores. Glándula tiroides heterogénea. Pequeña hernia hiatal por deslizamiento.

IMPRESIÓN DIAGNÓSTICA:
Nódulo periférico en el lóbulo medio, de menor tamaño que en examen previo. Enfermedad intersticial pulmonar leve, estable. Bronquiectasias bilaterales. Leve derrame pericárdico. Pequeña hernia hiatal.